Tomografía computada de tórax
Hallazgos: Aorta de trayecto y calibre habitual, no se observan placas de ateroma significativas, ni hematomas intramurales en la fase no contrastada. Se obtiene adecuado contraste de la aorta, sin identificarse signos sugerentes de disección aórtica o úlceras penetrantes. Sus ramas principales, tronco celíaco, arteria mesentérica superior e inferior, arterias renales y arterias ilíacas de trayecto y calibre habitual. Tronco pulmonar de adecuado tamaño, mide 22 mm previo a su bifurcación. No es observan defectos de llene sugerentes de TEP, en este estudio no dirigido. Corazón de adecuado tamaño. No se observa linfonodos mediastínicos.
Impresión diagnóstica: Examen sin hallazgos sugerentes de síndrome aórtico agudo.